Informe de TC de tórax
Hallazgos: Cambios postquirúrgicos con prótesis aórtica posterior a la emergencia de los vasos supra aórticos hasta la aorta descendente intratorácica, caudal a su inserción distal de la prótesis, en la aorta infradiafragmática se identifica un FLAP de disección de un segmento corto adyacente al cual se identifican materiales de embolización (COILS), del lumen falso emerge del tronco celíaco. Cambios postquirúrgicos con instalación de stent en la arteria renal izquierda. Aorta torácica de calibre y trayecto conservados en todos sus segmentos. Medidas de la aorta: Segmento Medida (mm) Anillo valvular aórtico 34 Porción sinusal 28 Unión sino-tubular 26 Aorta ascendente proximal 30 Aorta ascendente distal 30 Arco aórtico transverso 26 Arco aórtico distal 26 Istmo 26 Aorta descendente 24 Aorta infradiafragmática 23 Aorta a la altura de la arteria mesentérica superior 22 Aorta a la altura de las arterias renales 21 Aorta infrarrenal 20 Tronco de la arteria pulmonar de 36 mm de diámetro. Corazón de tamaño normal. Linfonodos mediastínicos de tamaño normal. Superficies pleurales y pericardio sin alteraciones. Árbol traqueo-bronquial principal permeable. Bronquiectasias varicosas en el segmento apicoposterior del lóbulo superior izquierdo. Pulmones adecuadamente insuflados, sin imágenes de condensación ni nódulos de milímetros. Bandas atelectásicas bibasales. Gran hernia hiatal con ascenso del estómago y asas de intestino delgado del tórax. Esqueleto torácico sin lesiones. Importante escoliosis dorso lumbar de convexidad izquierda. Espondilosis dorsal.
Impresión: Disección de la aorta infradiafragmática, con elementos de embolización a este nivel. Aumento de tamaño la arteria pulmonar. Bronquiectasia varicosa en segmento ápico posterior. Gran hernia hiatal, sin signos de complicación.